Tomografía computada de tórax

Descripción de hallazgos:
Árbol traqueobronquial principal permeable. Cisura accesoria de la vena ácigos. Retículo periférico en segmentos medios y basales, sin claro gradiente ápico basal, asociado a opacidades en vidrio esmerilado de predominio en lóbulos inferiores con áreas de atrapamiento aéreo en el menos tres lóbulos, y bronquiectasias y bronquiolectasias por tracción. No se observan áreas de paralización. Estos hallazgos se mantienen de similar extensión y características respecto al previo. Nódulos pulmonares de 3 mm en el segmento anterior del lóbulo superior derecho (imagen 109), en segmento ápico posterior izquierda (imagen 79 y superior del lóbulo inferior izquierdo (imagen 78), todos sin cambios. Leve enfisema paraseptal. Superficies pleurales y pericardio sin alteraciones. Corazón de tamaño normal. Calcificaciones coronarias y en el plano valvular aórtico. Grandes vasos mediastínicos de trayecto y calibre normal. Placas calcificadas aórticas y de los troncos supraaórticos. Stent en el origen de la arteria subclavia izquierda sin cambios de posición. No se identifican linfonodos mediastínicos aumentados de tamaño. Hernia hiatal por deslizamiento. Pequeñas nefrolitiasis izquierda no obstructivas. Lesión hipodensa parcialmente exofítica renal derecha de 21 mm. Dilatación de la vía biliar extrahepática hasta 15 mm en el hepático común. Esqueleto torácico visible sin lesiones de aspecto agresivo. Cambios degenerativos multisegmentarios de la columna dorsal con retrolistesis grado I de T12.

Impresión:
Estabilidad de la enfermedad pulmonar intersticial difusa fibrosante con patrón inconsistente con UIP. Dentro diagnóstico diferencial considerar neumonitis por hipersensibilidad crónica. Pequeños nódulos pulmonares bilaterales estables. Leve enfisema pulmonar. Ateromatosis aortocoronaria y de troncos supraaórticos. Hernia hiatal. Dilatación de la vía biliar extrahepática sin factor obstructivo evidente en este estudio. Nefrolitiasis izquierda no obstructiva. Lesión renal derecha no caracterizable.